TC de tórax
Hallazgos: Árbol traqueo-bronquial principal permeable. No se observa imágenes de condensación ni nódulos sospechosos. Superficies pleurales y pericardio sin alteraciones. Corazón de tamaño normal. Imagen calcificada epipericárdica izquierda, de carácter inespecífico, sin cambios. Aorta torácica de calibre conservado. Arteria pulmonar de calibre en el límite de la normalidad. Ateromatosis calcificada aortica y de vasos coronarios. No se observan linfonodos mediastínicos aumentados de tamaño. Esqueleto torácico sin lesiones traumáticas ni infiltrativas evidentes. Reservorio subcutáneo en región pectoral superior derecha con extremo distal de catéter en vena cava superior.
Impresión: Examen sin evidencias de diseminación intratorácica de primario conocido.